Hallazgos:
Árbol traqueobronquial principal permeable. Presencia de pequeño traqueocele posterolateral derecho. Grandes vasos mediastínicos de calibre normal. Como variante anatómica se observa origen común del tronco arterial braquicefálico y de la arteria carótida común izquierda Bronquiectasias cilíndricas y varicosas en el segmento anterior del lóbulo superior derecho y el segmento posterior, asociado a atelectasia pulmonar. También se observan escasas bronquiectasias en el segmento apical y segmento medial del lóbulo medio. Este último segmento se observa también atelectásico. No se observa derrame pleural ni pericárdico No se observan adenopatías mediastínicas Corazón de tamaño normal. Calcificaciones parietales aórticas, troncos supraaórticos y arterias coronarias. Posible foco enostótico en el cuerpo vertebral de D6. No se observan otras lesiones óseas torácicas de aspecto destructivo. Pequeña hernia hiatal por deslizamiento.

Impresión diagnóstica:
Bronquiectasias segmentarias y subsegmentarias en el LSD y medio, con atelectasia parcial de ambos lóbulos. Ateromatosis calcificada aórtica, en el origen de los troncos supraaórticos y en la arteria coronaria izquierda. Pequeña hernia hiatal por deslizamiento.